TC DE TÓRAX

HALLAZGOS:
Derrame pleural bilateral de leve cuantía. No se observa nódulos pulmonares. No se observa linfonodos mediastínicos aumentados de tamaño. Placas calcificadas en las paredes aórticas. Tronco arterial braquiocefálico derecho elongado y tortuoso. Nódulo hipodenso en el lóbulo tiroideo derecho de aproximadamente 2 cm de diámetro. Cámaras cardíacas de tamaño normal. No se observa derrame pericárdico.